Informe de TC de tórax

Descripción de hallazgos:
Traquea y bronquios permeables, de calibre conservado. Engrosamiento bronquial bilateral de contorno liso, más evidente en el lóbulo inferior derecho. Parénquima pulmonar de estructura normal, sin focos de condensación o nódulos sospechosos. Bandas atelectásicas bilaterales, y atelectasia del segmento basal posterior izquierdo con broncograma aéreo en su espesor. Superficies pleurales, sin derrame. Corazón aumentado de tamaño. Calcificaciones en el plano de la válvula mitral. Pericardio sin alteraciones. Grandes vasos mediastínicos de trayecto normales. Aumento de calibre del tronco de la arteria pulmonar, mide 36 mm. No se observan linfonodos mediastínicos aumentados de tamaño. Esqueleto torácico sin lesiones. Nódulo suprarrenal izquierdo de 47 mm, con gruesas calcificaciones en su espesor. Fracturas costales con signos de consolidación.

Impresión diagnóstica:
Signos inflamatorios bronquiales. Atelectasias basales bilaterales. Cardiomegalia. Aumento de calibre de la arteria pulmonar sospechoso de hipertensión pulmonar. Nódulo suprarrenal izquierdo de naturaleza no precisable. Se sugiere evaluar dirigidamente.